TC de tórax

Hallazgos:
Adecuado contraste de arteria pulmonar y ramas segmentarias. Defectos de llene en las ramas arteriales pulmonares para los segmentos basales del lóbulo inferior derecho y ramas basal posterior y basal lateral del lóbulo inferior izquierdo. Arteria pulmonar de calibre normal, mide 24 mm en el tronco. Cámaras cardiacas de tamaño normal, sin desviación de septo y con relación VD/VI menor a 1. Árbol tráqueo-bronquial principal permeable. Aorta permeable y de calibre conservado, con extensas placas de ateroma parietales en troncos supraaorticos, con estenosis crítica en el origen de la arteria subclavia izquierda. La arteria vertebral izquierda nace desde el arco aórtico. Bandas atelectasicas en lobulo inferior derecho. Derrame pleural izquierdo asociado a areas de consolidacion y opacidades en vidrio esmerilado perifericas. No se observa linfonodos mediastínicos aumentados de tamaño. Imagen quistica renal izquierda de 8 mm. Leve dilatación de la via biliar intra y extrahepatica, mide hasta 10 mm en el coledoco.

Impresión:
Tromboembolismo pulmonar bilateral sin signos de sobrecarga ventricular derecha. Derrame pleural izquierdo. Ateromatosis calcica aortica y de troncos supraaorticos. Estenosis critica de arteria subclavia izquierda.